Hallazgos: Tráquea y bronquios principales sin alteraciones. Pulmones adecuadamente insuflados, sin nódulos evidentes ni focos de condensación. Vasos mediastínicos de calibre conservado. La arteria pulmonar mide 29 mm, la aorta ascendente 29 mm y la descendente 24 mm. Calcificaciones parietales aorticas. No se observan linfonodos mediastínicos, hiliares ni parietales aumentados de tamaño. Pericardio sin alteraciones. Corazón de tamaño normal. Estructura ósea sin alteraciones significativas.
Impresión diagnóstica: Examen sin hallazgos significativos.